TC de tórax
Hallazgos: Se logra adecuado contraste a nivel de arteria pulmonar y ramas segmentarias. No se observan defectos de llene sugerentes de trombos. Arteria pulmonar a nivel de la bifurcación de calibre normal. Cámaras cardiacas de tamaño normal, sin desviación de septo y con relación VD/VI menor a 1. Árbol tráqueo-bronquial principal permeable. Grandes vasos mediastínicos de trayecto y calibre normal. Aorta toracica de calibre normal, sin signos de diseccion ni hematoma mural. Valvula protésica aórtica bien posicionada, sin colecciones periprotesicas. Pulmones bien insuflados, sin imágenes de condensación ni nódulos. No se observa derrame pleural. No se observa linfonodos mediastínicos aumentados de tamaño. Linfonosos mediastínicos e hiliares derechos calcificados. Signos de no union de la esternotomía con separacion de hasta 6 mm en el manubrio del esternón, sin colecciones ni cambios del tejido adiposo circundante, y con fragmentos de borde esclerótico sin osteolisis, con algunos osteofitos. La esternotomia del cuerpo presenta consolidación osea madura, los alambres de sutura están indemnes.
Impresión diagnóstica: Examen sin evidencia de síndrome aortico agudo ni tromboembolismo pulmonar. Signos de no unión de esternotomía en manubrio, con cambios degenerativos de los fragmentos.